Descripción de hallazgos:
Adecuado contraste de la arteria pulmonar y sus ramas, dilatación y defectos de llenado centrales hipodensos en ramas subsegmentarias basales anteromedial y lateral del lóbulo inferior izquierdo, compatibles con trombos. Tronco de la arteria pulmonar de calibre normal. Corazón de tamaño normal, no se observa derrame pericárdico. Aorta torácica permeable y de calibre normal. Moderado derrame pleural bilateral, con densidad de agua, mayor a derecha, este último presenta algunos contornos convexos. Linfonodos prevascular derecho, diafragmáticos anteriores bilaterales y retrocrurales de hasta 17 mm. También se observa adenopatías en las cadenas mamarias internas de hasta 8 mm Vía aérea principal permeable. Atelectasia parcial de los lóbulos inferiores. Pequeño foco de vidrio esmerilado subpleural en el segmento anterior del lóbulo superior izquierdo. Pequeños nódulos pulmonares sólidos en el segmento apical del lóbulo superior derecho y lateral del lóbulo medio, de 4 mm Sin lesiones óseas de carácter agresivo.

Impresión diagnóstica:
Tromboembolismo pulmonar subsegmentario izquierdo de aspecto agudo, sin signos de sobrecarga ventricular derecha. Moderado derrame pleural bilateral, a derecha con signos de loculación. Adenopatías mediastínicas y en cadenas mamarias internas. Pequeño foco de vidrio esmerilado del lóbulo superior izquierdo, que puede ser inflamatorio. Pequeños nódulos pulmonares derechos de naturaleza indeterminada.